TC DE TÓRAX

HALLAZGOS:
Árbol tráqueo-bronquial principal permeable. Grandes vasos mediastínicos de trayecto y calibre normales. Calcificaciones en pared de aorta y arterias coronarias. Pulmones bien insuflados, sin imágenes de condensación. Nódulos de 5mm en el segmento basal anteromedial del LII, de 3mm en el segmento superior del LID y de 2 mm en el segmento basal lateral del LID, sin cambios respecto a exámen previo. No se observa derrame pleural. No se observa linfonodos mediastínicos aumentados de tamaño. Corazón de tamaño normal.

IMPRESIÓN DIAGNÓSTICA:
Nódulos pulmonares bilaterales, estables desde marzo 2011. Ateromatosis multisegmentaria.